Tomografía computada de tórax

Hallazgos:
Vía aérea principal permeable. Tubo traqueal con extremo distal a 28 mm de la carina. Sin cambios significativos en la atelectasia completa del lóbulo inferior izquierdo. Mejor expansión pulmonar del lóbulo inferior derecho, persistiendo atelectasias subsegmentarias basales posteriores. Múltiples nódulos pulmonares de centro hipodenso y distribución predominante periférica, algunos de los cuales han disminuido de tamaño. Con la mayor expansión del lóbulo inferior derecho se han hecho evidentes algunos focos nodulares de condensación. El nódulo cavitado de segmento anterior del LSD se observa de menor tamaño aunque muestra similar extensión hacia el tejido adiposo extrapleural, contactando el plano muscular intercostal profundo. Un pequeño nódulo en el lóbulo superior derecho (imagen 68) también muestra cavitación. Persisten los focos de condensación y opacidades en vidrio esmerilado del lóbulo superior derecho, con discreto aumento del vidrio. Disminución del derrame pleural bilateral, actualmente leve, con signos de loculación a izquierda. Se han instalado dos catéteres de drenaje pleural derecho e izquierdo, en el aspecto posterior de ambas cavidades pleurales. Dilatación del tronco arterial pulmonar, mide 40 mm. Cardiomegalia. Catéteres venosos centrales yugulares bilaterales, con extremos distales en vena cava superior. Sonda enteral con extremo distal infradiafragmático. Adenopatías paratraqueales inferiores derechas sin variación significativas. Nódulos hipodensos tiroideos, sin cambios. Persisten algunos signos de sinovitis glenohumeral derecha. En segmentos visibles de los músculos pectorales las colecciones impresionan haber disminuido de tamaño. Resto sin cambios.

Impresión:
Múltiples nódulos pulmonares bilaterales, con escasos cavitados, sugerentes de embolias sépticas, algunos de los cuales han disminuido de tamaño. Persisten las imágenes de condensación, haciéndose evidentes también otros focos en las áreas del lóbulo inferior derecho que actualmente se observan mejor insufladas. Derrame pleural bilateral, que ha disminuido en cuantía. Signos de loculación a izquierda, con drenajes pleurales in situ. Disminución de tamaño de las colecciones de la pared torácica derecha. Resto del estudio no presenta cambios significativos.